Informe de TC de tórax
Hallazgos: Árbol tráqueo-bronquial principal permeable. Atelectasias de los segmentos basales lateral y posterior del lóbulo inferior derecho y otra lineal en segmento superior. Pequeño bolsillo de derrame pleural loculado en segmento basal lateral del lóbulo inferior derecho, con espesor de 1,6 cm, de densidad líquida y sin burbujas de gas. Asocia realce liso de las hojas pleurales. No se observan imágenes de condensación ni nódulos sospechosos. Pericardio sin alteraciones. Corazón de tamaño normal. Grandes vasos mediastínicos de calibre y trayecto conservado. Escasas calcificaciones parietales de la aorta. Se observan algunos linfonodos paratraqueales bilaterales y pequeñas adenopatías hiliar derecha y subcarinal de hasta 12 mm, posiblemente reactivas. Esqueleto torácico sin lesiones traumáticas ni infiltrativos evidentes. Cambios degenerativos en columna torácica.
Impresión: Pequeño lóculo de derrame pleural basal derecho. Atelectasias segmentarias del lóbulo inferior derecho. Ateromatosis aórtica leve.